TC de tórax
Hallazgos: Árbol traqueo bronquial principal permeable. Escasas secreciones traqueobronquiales y engrosamiento bronquial. Pulmones sin imágenes de condensación. No han aparecido nódulos de aspecto sospechoso. Persisten las áreas de retículo subpleural en ambos lóbulos inferiores asociado a bronquielectasias por tracción, sin cambios significativos. No se observa panal. Bandas atelectásicas subsegmentarias en el lóbulo superior derecho lóbulo medio y ambas bases pulmonares. Mínimo enfisema paraseptal y centroacinar y escasos quistes aéreos de hasta 14 mm, sin cambios. Superficies pleurales y pericardio sin alteraciones. Corazón de tamaño normal. Grandes vasos mediastínicos de trayecto y calibre normales. Placas ateromatosas hipodensas aórticas, mínimamente calcificadas y una placa calcificada en el origen de la arteria subclavia derecha. No se identifican linfonodos mediastínicos ni hiliares aumentados de tamaño. Anastomosis esófago enteral término lateral. Nódulos tiroideos, de hasta 13 mm, sin cambios. Esqueleto torácico sin lesiones traumáticas ni infiltrativas evidentes. Cambios degenerativos dorsales multisegmentarios.
Impresión diagnóstica: Examen sin evidencias de diseminación intratorácica de primario conocido. Mínimo enfisema pulmonar. Leve compromiso pulmonar intersticial bibasal sin variación significativa. Ateromatosis aórtica y de vasos supraaórticos. Nódulos tiroideos. Resto del estudio, sin cambios significativos.